Informe de TC de tórax
Hallazgos: Árbol tráqueo-bronquial principal permeable. Aumento de tamaño alguno de los nódulos pulmonares bilaterales. Modo ejemplo nódulos en el segmento basal posterior del lóbulo inferior derecho miden actualmente 11 mm (previo 7 mm) (imagen 186) y 6 mm (previo 4 mm) (imagen 166) y, otro nódulo ubicado en el segmento apical del lóbulo superior derecho, actualmente mide 7 mm (previo 5 mm) (imagen 90). Dos nódulos en el segmento superior del lóbulo inferior derecho actualmente mide en 6 y 4 mm (previo de 3 y 2 mm) (imágenes 147 y 150). Han aparecido nódulos de 3 mm segmento basal posterior del lóbulo inferior derecho (imagen 166) y en el segmento lateral del lóbulo medio (imagen 164). No se observan imágenes de condensación. Superficies pleurales y pericardio sin alteraciones. Corazón de tamaño normal. Stent en ADA y calcificaciones coronarias. Secuela de infarto septoapical del VI, con un trombo intracavitario apical de menor tamaño, mide aproximadamente 15 x 8 mm (previo 20 x 12 mm). Grandes vasos mediastínicos de trayecto y calibre normales. Reservorio de quimioterapia en la región pectoral derecha, con el extremo distal del catéter en la unión cavoatrial. Placas de ateroma calcificadas parietales aórticas. Dos pequeñas adenopatías epipericárdica derechas de hasta 7 mm (previo 3 mm). No se observa otros linfonodos mediastínicos aumentados de tamaño. Esqueleto torácico sin lesiones de carácter agresivo. Ginecomastia bilateral, sin cambios.
Impresión: Progresión de tamaño y número de nódulos pulmonares bilaterales. Aparición de adenopatías epipericárdicas derechas. Trombo intracavitario apical del VI de menor tamaño. Resto del examen sin cambios significativos que consignar.